Tomografía computada de tórax
Hallazgos: Tráquea y bronquios permeables. Leve dilatación bronquial cilíndrica basal izquierda. Persiste ascenso del hemidiafragma derecho y atelectasia subsegmentaria en lóbulo medio y lóbulo inferior ipsilateral. No se han agregado lesiones nodulares pulmonares ni áreas de condensación. No hay evidencias derrame pleural. Corazón de tamaño normal. Ateromatosis aorto coronaria, sin cambios. Arteria pulmonar sin variación de tamaño. No se han agregado adenopatías en el mediastino. Reservorio derecho con catéter venoso subclavio derecho con extremo distal en la unión cavo atrial. Nódulo tiroideo derecho sólido de 11 mm, sin variación y otros pequeños nódulos hipodensos a izquierda. Pequeña hernia del hiato por deslizamiento. No se han agregado lesiones óseas destructivas. Pequeña imagen densa mamaria derecha.
Impresión: Examen sin evidencias de diseminación al tórax. No hay variaciones significativas respecto del control tomográfico previo.